Tomografía computada de tórax

Descripción de hallazgos:
Tráquea y bronquios principales permeables. No se observa imagen de condensación. Atelectasias subsegmentarias en lóbulo superior derecho y lóbulos inferiores. Nódulo sólido de 7 mm (imagen 124) en el segmento lateral del lóbulo medio, de 3 mm (imagen 122) en segmento medial del lóbulo medio, de 2 mm (imagen 156) en segmento basal lateral derecho y de 3 mm (imagen 65) en segmento anterior de lóbulo superior izquierdo. Superficies pleurales sin alteraciones. Corazón de tamaño normal. Pericardio sin alteraciones. Grandes vasos mediastínicos de trayecto y calibre normales. No se identifica linfonodos mediastínicos aumentado de tamaño. Adenopatías axilares y retropectorales derechas de hasta 24 mm. En la mama derecha se observa un tejido de márgenes irregulares que compromete piel y tejido celular subcutáneo, con una extensa solución de continuidad baja de aproximadamente 10 cm, infiltra los músculos pectorales subyacentes. Linfonodos mamarios derechos levemente aumentados de tamaño, mal definidos. La arteria mamaria derecha es filiforme. Esqueleto torácico sin lesiones de aspecto agresivo.

Impresión:
Neoplasia mamaria derecha ulcerada, con infiltración del plano muscular pectoral subyacente y adenopatías axilares derechas. Nódulos pulmonares bilaterales, que pueden corresponder a implantes secundarios.